TC de tórax

Hallazgos:
Tráquea y bronquios principales permeables. En el parénquima pulmonar se visualiza un nódulo subpleural de 4 mm. en el segmento basal lateral del lóbulo inferior izquierdo, que no ha variado respecto a estudio previo disponible. No se observa nuevos nódulos pulmonares. No hay adenopatías mediastínicas. Aorta , arteria pulmonar de calibre y trayecto normal. Corazón de tamaño normal. No hay derrame pleural ni pericárdico. No se demostró lesiones óseas.

Impresión:
Nódulo estable del lóbulo inferior izquierdo. No hay evidencias de extensión intratorácica de su enfermedad de base.